TC de tórax

Hallazgos:
Aorta torácica de calibre y trayecto conservados en todos sus segmentos. Dilatación del tronco de la arteria pulmonar de 30 mm de diámetro. Arterias lobares pulmonares de 2 mm de diámetro. Corazón de tamaño normal. Linfonodos mediastínicos de tamaño normal. Superficies pleurales y pericardio sin alteraciones. No observo adenopatías. Árbol traqueo-bronquial principal permeable. Bronquiectasias cilíndricas en lóbulo medio, língula y lóbulos inferiores, con opacidades en vidrio esmerilado. Se asocia a leve engrosamiento del intersticio. Imagen de enfisema centrolobulillar en segmento apical del LSD. Nódulo de 8 mm en el segmento lateral basal del LII. Esqueleto torácico sin lesiones.

Impresión:
Hallazgos sugerentes de enfermedad pulmonar intersticial difusa de patrón no consistente con UIP. Las bronquiectasias sugieren asociación con enfermedad de la vía aérea, y las opacidades en vidrio esmerilado podrían estar en contexto de sobreinfección vs hemorragia alveolar en el contexto de hemoptisis. Se sugiere correlacionar con laboratorio y controlar. Dilatación del tronco de la arteria pulmonar sugerente de hipertensión pulmonar. Nódulo pulmonar del LII de naturaleza indeterminada.